TC DE TÓRAX

DESCRIPCIÓN DE HALLAZGOS:
Árbol traqueo bronquial principal permeable. No se observan focos de condensación. Persiste opacidad triangular en relación a la cisura izquierda (imagen 254), compuesta principalmente por tejido adiposo. Corazón de tamaño normal. No se observa derrame pericárdico. Grandes vasos mediastínicos de calibre y trayecto normales. Placas de ateroma calcificadas aórticas. No se observan linfonodos mediastínicos aumentados de tamaño. Esqueleto torácico sin lesiones óseas traumáticas ni infiltrativas evidentes. Reservorio de quimioterapia subcutáneo en región pectoral derecha con extremo distal en vena cava superior.

IMPRESIÓN:
Opacidad triangular en relación a cisura izquierda de aspecto no agresivo. Ateromatosis aórtica.